Tomografía computada de tórax

Descripción de hallazgos:
Tráquea y bronquios principales permeables. Derrame pleural izquierdo leve, con algunas burbujas de gas. Dos tubos pleurales izquierdos, uno en la cisura mayor y otro en la región apicoposterior del espacio pleural. Atelectasia parcial del pulmón izquierdo y algunos focos de relleno alveolar peribroncovasculares en el lóbulo inferior. Atelectasias en banda en la base pulmonar derecha. Grandes vasos mediastínicos de calibre conservado. Adenopatías paraaórticas y prevasculares izquierdas de hasta 11 mm. Corazón de tamaño normal. Leve derrame pericárdico. Enfisema partes blandas de la pared torácica en relación al sitio de entrada de los tubos pleurales. Sin lesiones óseas de carácter agresivo.